Hallazgos:
Tubo traqueal bien situado. Opacidades en vidrio esmerilado y de relleno alveolar bilateral, con leve disminución de los focos en el lóbulo inferior derecho al comparar con estudio anterior. Derrame pleural derecho sin variaciones. Tubo de drenaje pleural sin cambios de posición. Derrame pleural izquierdo leve con signos de tabicación y engrosamiento pleural en la región basal con bolsillo no mayor de 40 ml. Grandes vasos del mediastino y corazón sin cambios. Linfonodos mediastínicos levemente aumentados de tamaño. Vías venosas con extremo en vena cava superior y en aurícula. Signos de trombosis de vena yugular derecha.